Hallazgos:
Tubo traqueal bien posicionado, tráquea y bronquios principales permeables. Pulmones poco insuflados, múltiples focos de consolidación de distribución peribronquial. Derrame pleural bilateral de moderada cuantía y leve derrame pericárdico. Aorta y arteria pulmonar de calibre normal. Vía venosa central con extremo en aurícula derecha. Disminución de la densidad espontánea del pool sanguíneo, signo de anemia severa. Aumento generalizado de la densidad del tejido adiposo subcutáneo y mediastínico.

Impresión:
Múltiples focos de consolidación bilaterales. Derrame pleural bilateral de leve cuantía. Leve derrame pericárdico. Edema generalizado.